Tomografía computada de tórax
Antecedentes: Búsqueda de neoplasia oculta, enfermedad renal crónica en etapa V.
Hallazgos: Vía aérea principal permeable. No se observa focos de condensación ni nódulos pulmonares de carácter sospechoso. No se observa derrame pleural. Superficie pleural lisa. Grandes vasos mediastínicos permeables y de calibre normal. Escasas placas de ateroma parietales aórticas. Catéter yugular derecho con extremo distal en aurícula derecha. Corazón de tamaño conservado, con aumento de grosor de la pared del VI. Calcificaciones en arterias coronarias. No se observa derrame pericárdico. No se identifica adenopatías mediastínicas ni axilares. No se observan lesiones óseas destructivas.
Impresión: Ateromatosis aortocoronaria. Leve hipertrofia ventricular izquierda.